Informe de TC de tórax

Hallazgos:
Se observa un derrame pleural izquierdo de cuantía importante. En su espesor se observa algunas áreas espontáneamente hiperdensas que posiblemente corresponden a coágulos. Atelectasia pasiva del lóbulo inferior derecho. El tubo de drenaje pleural está en el plano de la cisura mayor y su extremo distal contacta con la pared de la aurícula derecha. Neumotórax derecho de escasa cuantía. Atelectasia y condensación del lóbulo medio. Finas bandas atelectásicas en el lóbulo inferior izquierdo. Cámaras cardíacas de tamaño normal. En el lóbulo hepático derecho se observa un extenso trayecto hipodenso, compatible con lesión traumática. No hay evidencias de sangrado activo.